TOMOGRAFÍA COMPUTADA DE TÓRAX
HALLAZGOS: Árbol tráqueo-bronquial principal permeable. Discreto engrosamiento de paredes bronquiales. Grandes vasos mediastínicos de trayecto y calibre normales. No se observa focos de condensación ni nódulos pulmonares sospechosos. No se observa derrame pleural ni pericárdico. No se identifica adenopatías mediastínicas. Corazón de tamaño normal. Reservorio de quimioterapia ubicado en el plano subcutáneo de la región pectoral superior derecha, con catéter yugular ipsilateral cuyo extremo distal se ubica en la vena cava superior. Ateromatosis calcificada en arterias coronarias y aorta descendente. No se observa lesiones óseas torácicas destructivas Cálculo renal derecho de 3 mm, sin hidronefrosis.
IMPRESIÓN: Ateromatosis aortocoronaria. Nefrolitiasis derecha no obstructiva.